Descripción de hallazgos: Tráquea y bronquios permeables. Pulmones adecuadamente insuflados sin imágenes de condensación ni nódulos. Superficies pleurales normales, sin derrame. Corazón de tamaño normal. Aorta torácica y arteria pulmonar de calibre conservado. Placas de ateroma en la pared aórtica y en arteria DA. No se observan linfonodos mediastínicos aumentados de tamaño. Espondilosis multisegmentaria incipiente, no se observan lesiones traumáticas ni infiltrativas evidentes.
Impresión diagnóstica: Aterosclerosis aórtica y coronaria.